Tomografía computada de tórax
Antecedentes clínicos: Obs tromboembolismo pulmonar.
Hallazgos: En el territorio vascular pulmonar no se observan defectos de llene que sugieran trombos. El tronco de la arteria pulmonar mide 22 mm. Corazón de tamaño normal. No se observan signos de sobrecarga derecha. Aorta de trayecto y calibre conservado. Linfonodos hiliares y mediastínicos de tamaño normal. Vía aérea permeable. Parénquima sin focos de condensación o nódulos mayores de 5 mm. Bandas atelectásicas subsegmentarias basales. No se observa derrame pleural. Pequeños nódulos tiroideos. Estructura ósea sin lesiones.
Impresión diagnóstica: Examen sin evidencia de tromboembolismo pulmonar.